TC de tórax

Descripción de hallazgos:
Ascenso del hemidiafragma izquierdo. Vía aérea principal permeable, con secreciones traqueales. Engrosamiento bronquial leve. No se observa focos de condensación ni nódulos pulmonares mayores de 5 mm. Nódulo calcificado apical derecho, benigno. Superficie pleural lisa, sin derrame. Grandes vasos mediastínicos de calibre conservado. Calcificaciones parietales aórticas. Corazón de tamaño normal, sin derrame pericárdico. No se observa adenopatías mediastínicas. Catéter de derivación por trayecto subcutáneo en hemitórax derecho. Numerosas pequeñas imágenes hipodensas en el esqueleto axial.

Impresión:
Imágenes hipodensas en el esqueleto axial, inespecíficas. Ateromatosis aórtica.